INFORME DE TC DE TÓRAX

ANTECEDENTES:
CA esófago tercio medio

DESCRIPCIÓN DE HALLAZGOS:
Tráquea y bronquios principales permeables. Aorta de calibre normales. Tronco de la arteria pulmonar de calibre normal. Defectos de llene en ramas arteriales segmentarias del lóbulo inferior derecho. No se observa linfonodos mediastínicos aumentados de tamaño. Cámaras cardíacas de tamaño normal. No se observa derrame pericárdico. No se observan nódulos pulmonares ni foco de condensación. Tractos lineales de aspecto residual en los lóbulos inferiores.

IMPRESIÓN:
Tromboembolía pulmonar segmentaria sin signos sobrecarga del VD. Sin evidencia de diseminación de lesión de esófago.